TC de tórax
Hallazgos: Árbol traqueo-bronquial principal permeable. No se observan imágenes de condensación. No se identifica nódulos pulmonares mayores de 3 mm Pequeñas opacidades nodulares, parcialmente calcificadas en el segmento apical de lóbulo superior derecho, que se asocian a retracción de la pleura adyacente y finas bandas parenquimatosa, posiblemente cicatriciales. Granuloma calcificado paracisural derecho. Bandas atelectásicas subsegmentarias bibasales, con una de mayor tamaño en el segmento superior del lóbulo inferior derecho asociada leve dilatación bronquial. Quiste aislado en lóbulo superior derecho de 7 mm. No se observa derrame pleural ni pericárdico. Grandes vasos mediastínicos de calibre y trayecto conservados. Corazón de tamaño normal. No se identifican linfonodos hiliares ni mediastínicos aumentados de tamaño. Signos de neumoperitoneo.
Impresión: El estudio torácico sin hallazgos patológicos significativos. Signos de neumoperitoneo.